TC DE TÓRAX
DESCRIPCIÓN DE HALLAZGOS: Árbol traqueo-bronquial principal permeable. Pulmones adecuadamente insuflados. Opacidades en vidrio esmerilado de distribución periférica, alguna de ellas condensantes, que comprometen todos los lóbulos pulmonares. Bandas parenquimatosas subpleurales bibasales y en la língula. No se identifican nódulos sospechosos mayores de 5 mm. Superficies pleurales y pericardio sin alteraciones. Corazón de tamaño normal. Grandes vasos mediastínicos de trayecto y calibre normales. Placas parietales calcificadas en el arco aórtico y en el origen de la arteria subclavia izquierda. No se observan linfonodos mediastínicos mayores a 10 mm. Esqueleto torácico sin lesiones traumáticas ni de aspecto agresivo.
IMPRESIÓN DIAGNÓSTICA: Hallazgos altamente sugerentes de neumonía por COVID-19. Ateromatosis del arco aórtico y en el origen de la arteria subclavia izquierda.